Descripción de hallazgos: Árbol tráqueo-bronquial principal permeable. No se observa imágenes de condensación. Nódulo pulmonar de 5 mm en el LID (imagen 173). Otros pequeños nódulos calcificados. No se observa nódulos sospechosos. Opacidades parenquimatosa aspecto atelectásico su pleurales posteriores derechas. Banda atelectásica basal del LII. No se observa derrame pleural. Leve engrosamiento pleural parietal focal posterior. Corazón de tamaño normal. Pericardio sin alteraciones. Arteria pulmonar aumentada de calibre, mide 37 mm de diámetro. La aorta ascendente mide 35 mm. Calcificaciones parietales en arco aórtico, aorta descendente, coronarias, carótidas y subclavia izquierda. Nódulos tiroideos, de mayor tamaño en el lado izquierdo, de hasta 17 mm. No se observa linfonodos mediastínicos aumentados de tamaño. Esqueleto sin lesiones infiltrativas. Enfermedad degenerativa glenohumeral derecha.
Impresión diagnóstica: Nódulo pulmonar en el LID, inespecífico. Aumento calibre de la arteria pulmonar. Ateromatosis aorto - coronaria y de vasos supraaórticos. Nódulos tiroideos.